Descripción de hallazgos:
Examen con artefacto de movimiento respiratorio. Árbol traqueo-bronquial principal permeable. Bronquiectasias cilindricas en segmentos basales de lóbulo inferior derecho. Leve enfisema centrolobulillar bilateral. Atelectasia parcial de lóbulo superior izquierdo y completa del lóbulo inferior izquierdo. Material de sutura en la periferia del pulmón izquierdo y clip metálico mediastínico inferior izquierdo. Persiste opacidad parcialmente calcificada en el lóbulo superior izquierdo paramediastínica anterior, de aspecto residual. Moderado neumotórax loculado izquierdo y moderada cantidad de líquido hiperdenso organizado en la región anterior del espacio pleural izquierdo. Leve derrame pleural derecho. Tubo de pleurostomía con extremo distal la región posterosuperior del espacio pleural izquierdo. Corazón aumentado de tamaño. Extensas calcificaciones en arterias coronarias y signos de cirugía de revascularización miocárdica. Vasos supraaórticos de trayecto y calibre normal. Algunas placas de ateroma en tronco braquiocefálico derecho y aorta. No se observa linfonodos mediastínicos aumentados de tamaño. Fractura de arco posterior de 7ma costilla izquierda, de aspecto reciente secuelas de fracturas posteriores izquierdas. Esqueleto torácico sin lesiones infiltrativas. Enfisema de partes blandas de pared torácica izquierda. Lesiones hipodensas en lóbulo hepático derecho y renal izquierda, posiblemente quistes. Sobredistensión de la cámara gástrica por gas y contenido denso. Gastrostomía, bien posicionada.

Impresión diagnóstica:
Hemoneumotórax izquierdo organizado, de moderada cuantía. Leve derrame pleural derecho. Enfisema pulmonar leve. Bronquiectasias derechas. Fractura de 7mo arco costal izquierdo. Ateromatosis aortocoronaria. Cardiomegalia.